INFORME DE TC DE TÓRAX

HALLAZGOS:
Vía aérea principal permeable, con engrosamiento difuso leve de las paredes bronquiales. No se observa focos de condensación. Leve enfisema pulmonar paraseptal. Persiste sin cambios significativos la imagen nodular cavitada subpleural del segmento basal lateral del lóbulo inferior derecho, mide 6 mm. Pequeña imagen nodular de 2 mm periférica en el segmento anterior del lóbulo superior izquierdo (imagen 148) sin cambios. Grandes vasos mediastínicos permeables y de calibre conservado, con placas de ateroma calcificadas parietales aórticas. Corazón de tamaño normal. Calcificaciones coronarias. No se observa derrame pericárdico. Linfonodos mediastínicos normales. Sin lesiones óseas de carácter agresivo. Nódulo hipodenso renal izquierdo de aspecto quístico.

IMPRESIÓN DIAGNÓSTICA:
Pequeña imagen nodular cavitada del lóbulo inferior derecho, sin cambios. Leve enfisema pulmonar. Ateromatosis aortocoronaria.